DESCRIPCIÓN DE HALLAZGOS: Examen técnicamente adecuado, con adecuada opacificación de la arteria pulmonar y sus ramas. En control actual se observa repermeabilización de la arteria para el lóbulo inferior derecho, identificando sin embargo persistencia de las imágenes de defecto de llene en las ramas segmentarias basal medial y basal anterior compatibles con trombos. No se identifica el trombo subsegmentario del segmento anterior del lóbulo superior izquierdo. En la arteria para el lóbulo inferior izquierdo se observa un trombo lineal. Tronco de la arteria pulmonar de 29 mm de diámetro. Arterias bronquiales levemente dilatadas con origen en aorta descendente, miden hasta 2,5 mm. Dilatación ventricular derecha, con relación VD/VI mayor a 1. Resto de grandes vasos mediastínicos sin alteraciones. Linfonodos mediastínicos y retrocrurales de hasta 8 mm. Pericardio sin alteraciones. Árbol traqueo-bronquial principal permeable. Pulmones adecuadamente insuflados, sin imágenes de condensación. Han aparecido algunas opacidades nodulares mal definidas bilaterales de predomnio subpleural y basal, de hasta 10 mm. Esqueleto torácico sin lesiones traumáticas ni infiltrativas evidentes.
IMPRESIÓN: Hallazgos compatibles con tromboembolismo pulmonar crónico parcialmente repermeabilizado, con signos de sobrecarga derecha que sugiere una hipertensión pulmonar. Opacidades nodulares pulmonares bilaterales subpleurales, posiblemente inflamatorias.